HALLAZGOS: Estudio con artefacto de movimiento respiratorio en las bases pulmonares Árbol tráqueo-bronquial principal permeable, con escasas secreciones en su interior. Opacidades reticulares periféricas bilaterales, de predominio en ambas bases pulmonares, asociadas opacidades en vidrio esmerilado. Bronquiolectasias por tracción y panalización, las cuales predominan en el tercio medio y superior de ambos campos pulmonares, mayor a izquierda. Discreto engrosamiento de las paredes bronquiales. No hay focos de condensación ni nódulos sospechosos. Opacidades retráctiles en ambos lóbulos superiores, mayor a derecha. Tronco de la arteria pulmonar prominente, mide hasta 33 mm. Corazón de tamaño normal. Leve dilatación de la región apical del ventrículo izquierdo, que puede tener un origen secuelar isquémico. Aorta de calibre y trayecto normales, con placas de ateroma calcificadas aisladas. Calcificaciones en las arterias coronarias. No se observa derrame pleural ni neumotótax. Adenopatías prevasculares, inespecíficas. Esqueleto óseo sin evidencia de lesiones destructivas. Cambios degenerativos de la columna dorsal. Hernia hiatal con ascenso del fondo gástrico. Tiroides heterogénea con nódulos hipodensos.
IMPRESIÓN DIAGNÓSTICA: Enfermedad pulmonar intersticial difusa con elementos de fibrosis. Opacidades retráctiles en ambos lóbulos superiores, mayor a derecha, de aspecto secuelar actínico. Tronco de la arteria pulmonar aumentado de calibre, que puede estar en contexto de hipertensión pulmonar. Ateromatosis aórtica y coronaria.